DESCRIPCIÓN DE HALLAZGOS: Árbol tráqueo-bronquial principal permeable. No se identifica focos de condensación. Material de sutura y cambios de aspecto postquirúrgico en el lóbulo superior izquierdo. Pequeño nódulo sólido en el segmento basal posterior del lóbulo inferior izquierdo que actualmente mide 3 mm, previamente medía 5 mm (imagen 100). Ha desaparecido el otro pequeño nódulo de 3 mm, visto en examen previo. Nódulo sólido de 4 mm en el segmento superior del lóbulo inferior derecho (imagen 57), que antes medía 6 mm. Algunas bandas atelectásicas basales izquierdas, sin cambios. Corazón de tamaño normal. No se observa derrame pericáridico. No se identifica derrame pleural. Grandes vasos mediastínicos de calibre y trayecto normal. Se identifican una arteria bronquial derecha levemente dilatada hasta 3 mm. Esqueleto torácico sin lesiones destructivas con algunos focos de enostosis en algunos cuerpos vertebrales.
IMPRESIÓN: Nódulos pulmonares bibasales de menor tamaño que en examen previo. Cambios postquirúrgicos en el lóbulo superior izquierdo.